INFORME DE TC DE TÓRAX

HALLAZGOS:
Traquea y bronquios principales permeables. En el parénquima pulmonar no se observan nódulos ni signos de enfermedad intersticial. Superficies pleurales normales. En el mediastino los grandes vasos tienen configuración y calibre normal. Corazón de tamaño conservado. No se observan linfonodos hiliares o mediastínicos aumentados de tamaño. Nódulo tiroideo izquierdo de 1.6 cm aproximadamente.

IMPRESIÓN:
Tomografía computada de tórax sin hallazgos significativos. Nódulo tiroideo izquierdo.